Hallazgos:
Examen técnicamente adecuado, con buena opacificación de la arteria pulmonar y sus ramas. No se observan defectos de llene en el árbol arterial pulmonar compatibles con trombos. Tronco de la arteria pulmonar de 35 mm de diámetro. Cámaras cardiacas aumentadas de tamaño de manera global con relación VD/VI < 1. Ateromatosis coronaria. Aorta de trayecto y calibre conservados con calcificaciones parietales. Árbol traqueo-bronquial principal permeable. Pulmones adecuadamente insuflados, sin imágenes de condensación. Atelectasias subsegmentarias bibasales. Mínimo derrame pleural bilateral No se observan linfonodos mediastínicos aumentados de tamaño. Esqueleto torácico sin lesiones traumáticas ni infiltrativas evidentes. Cambios degenerativos de la columna dorsal.

Impresión diagnóstica:
Examen sin evidencias de tromboembolismo pulmonar. Aumento de calibre de la arteria pulmonar, lo que puede traducir hipertensión pulmonar.. Cardiomegalia. Ateromatosis aórtica y coronaria. Mínimo derrame pleural bilateral. Atelectasias subsegmentarias bibasales.